INFORME DE TC DE TÓRAX
HALLAZGOS: Árbol tráqueo bronquial principal permeable. El nódulo sólido del segmento posterior del lóbulo superior derecho no ha variado en tamaño, mide 10 mm. (imagen 56). El nódulo descrito en el segmento superior del lóbulo inferior derecho actualmente mide 4 mm., sin cambios (imagen 68). No se identifican nuevos nódulos ni focos de condensación. Superficies pleurales y pericardio sin alteraciones. Corazón de tamaño normal. Grandes vasos mediastínicos de calibre y trayecto normales. No se observan linfonodos hiliares ni mediastínicos aumentados de tamaño. Esqueleto torácico sin evidencias de lesiones traumáticas ni destructivas.
IMPRESIÓN: Control de Ca de colon con implantes pulmonares que muestran estabilidad en tamaño.